Informe de TC de tórax
Hallazgos: Árbol traqueo-bronquial principal permeable. Bronquiectasias cilíndricas aisladas en la língula. Ascenso del hemidiafragma izquierdo. Pulmones sin imágenes de condensación ni evidencias de enfermedad intersticial. No se observa nódulos pulmonares sospechosos. Atelectasia subsegmentaria lingular. Superficies pleurales y pericardio sin alteraciones. Corazón de tamaño normal. Grandes vasos mediastínicos permeables. Ateromatosis coronaria, aórtica y en origen de arterias carótida común izquierda y subclavia izquierda. Los troncos supraaórticos se encuentran elongados, el tronco arterial braquiocefálico derecho es un vaso largo, de disposición horizontal y su bifurcación determina "pinzamiento" de la vena braquiocefálica derecha, a nivel de la confluencia yugulo - subclavia, con disminución de su calibre en aproximadamente 50%. El tronco de la arteria pulmonar mide 24 mm. No se observa linfonodos mediastínicos aumentados de tamaño. Pequeña hernia hiatal por deslizamiento. Esqueleto torácico sin lesiones traumáticas ni infiltrativas evidentes. Imagen quística renal izquierda de 8 cm.
Impresión diagnóstica: Ateromatosis coronaria y aórtica. Menor calibre de vena braquiocefálica derecha secundario a compresión por troncos cervicales, según lo descrito. Hernia hiatal.